Descripción de hallazgos: Árbol tráqueo-bronquial principal permeable. Grandes vasos mediastínicos de trayecto y calibre normal. Pulmones bien insuflados, sin sombras de condensación. En segmento apicoposterior de LSI se observa un nódulo de 7 mm. con densidad en vidrio esmerilado No se observa derrame pleural. No se observa linfonodos mediastínicos aumentados de tamaño. Corazón de tamaño normal.
Impresión: Nódulo en vidrio esmerilado en LSI de naturaleza indeterminada. Se sugiere controlar.